TC de tórax

Hallazgos:
Árbol traqueo-bronquial principal permeable. No se observa foco de condensación ni nódulos pulmonares. Corazón de tamaño normal. Grandes vasos mediastínicos de calibre conservado. No se observa derrame pleural ni pericardico. No se identifican linofonodos mediastinicos mayores 10 mm. En el esqueleto torácico no se observan lesiones óseas destructivas. Algunos cambios degenerativos dorsales. Hernia hiatal por deslizamiento.

Impresión diagnóstica:
Examen sin evidencia de diseminación torácica de primario conocido. Hernia hiatal.